HALLAZGOS:
Tráquea y bronquios principales permeables. No se observa foco de condensación. Atelectasia subsegmentaria basal izquierda. Han regresado las opacidades en vidrio esmerilado presentes en estudio previo. En segmento anterior del lóbulo superior izquierdo se observa dos quistes, el mayor mide 2 mm sin cambios con respecto al estudio previo, mientras que el segundo mide 8 mm. Nódulos pulmonares bilaterales, todos menores de 4 mm, sin cambios con respecto a estudios previos. Pleura y pericardio impresionan normales. Corazón de tamaño normal. Grandes vasos mediastínicos de calibre y trayecto conservado. Linfonodos mediastínicos e hiliares de características normales. Esqueleto torácico sin lesiones traumáticas ni infiltrativas evidentes.

IMPRESIÓN:
Nódulos pulmonares bilaterales sin cambios respecto a estudios previos. Regresión de las áreas de atenuación de vidrio esmerilado descritas previamente.